TC de tórax

Descripción de hallazgos:
Leve engrosamiento de la pared de la tráquea en la región superior, inespecífico, que no se moviliza con las maniobras de tos. En el parénquima se observan nódulos pequeños de hasta 5 mm de diámetro (al menos 8) y un nódulo dominante en el segmento medial del lóbulo medio de 14, este último de contornos lobulados, bien delimitado y homogéneo. No se observan focos de condensación. Superficies pleurales normales. Grandes vasos del mediastino de trayecto y calibre conservados. Placa de calcio en la pared aórtica. Corazón de tamaño normal. Pericardio sin alteraciones. Linfonodos hiliares y mediastínicos de tamaño normal.

Impresión diagnóstica:
Nódulos pulmonares bilaterales con aspecto de implantes secundarios. Arterio-esclerosis aórtica.